Tomografía computada de tórax
Descripción de hallazgos: Vía aérea principal permeable. Leve engrosamiento parietal bronquial difuso. No identifico foco de condensación. Bandas parenquimatosas de aspecto cicatricial en lóbulo superior derecho, lóbulo medio, língula y segmento basal lateral del lóbulo inferior izquierdo, algunas de ellas se asocian a bronquielectasias por tracción. Una de ellas localizada en el segmento apical de mayor grosor mide hasta 24 x 6 mm en los ejes axiales y se sugiere controlar. Enfisema pulmonar centroacinar confluente en segmento basal lateral izquierdo y trazas de enfisema en el resto del parénquima. No se identifica derrame pleural ni neumotórax. Corazón de tamaño normal, con extensas calcificaciones en plano valvular aórtico. Sin derrame pericárdico. Grandes vasos mediastínicos de trayecto y calibre normales. No se observan adenopatías mediastínicas. Fractura antigua consolidada del tercer arco costal anterior izquierdo. No identifico lesiones óseas de aspecto agresivo en el esqueleto torácico.
Impresión: Sin evidencia de neumonía. Cambios parenquimatosos de aspecto cicatricial con múltiples bandas parenquimatosas, una de ellas de mayor grosor a lo habitual, se sugiere controlar. Enfisema pulmonar centroacinar, confluente en segmento basal lateral izquierdo. Extensas calcificaciones del plano valvular aórtico.